Informe de TC de tórax

Hallazgos:
Árbol traqueo-bronquial principal permeable. Nódulos menores de 3 mm en pulmón derecho. No se observan imágenes de condensación. Superficies pleurales y pericardio sin alteraciones. Corazón de tamaño normal. Grandes vasos mediastínicos de trayecto y calibre normales. No se observan linfonodos mediastínicos aumentados de tamaño. Esqueleto torácico sin lesiones.

Impresión:
Examen sin hallazgos sin hallazgos sugerentes de enfermedad pulmonar intersticial